DESCRIPCIÓN DE HALLAZGOS: Árbol traqueo-bronquial principal permeable. Se observa una disminución parcial de la atelectasia del lóbulo inferior derecho visualizándose ahora sólo a nivel del segmento basal medial. No se identifica atelectasia en el lóbulo inferior izquierdo. Importante disminución del derrame pleural derecho. No se identifica derrame pleural izquierdo. Corazón de tamaño normal. Leve derrame en pericardio. Grandes vasos mediastínicos de trayecto y calibre conservados. No se identifican linfonodos mediastínicos aumentados de tamaño. Esqueleto torácico sin lesiones.
IMPRESIÓN: Disminución del derrame pleural derecho asociado a reexpansión parcial del lóbulo inferior ipsilateral, con atelectasia residual del segmento basal medial. Resolución del derrame pleural izquierdo asociado a expansión del lóbulo inferior ipsilateral. Leve derrame pericardico.